Informe de TC de tórax
Hallazgos: Placas de ateroma en la pared aórtica. Troncos supraaórtico de calibre normal y permeable. Aneurisma de la aorta descendente parcialmente trombosado con un diámetro máximo de 58 mm. Las medidas de la aorta torácica son las siguientes: Región Medida (mm) Anillo valvular 23 Porción sinusal 32 Unión sinotubular 29 Aorta ascendente 37 Cayado aórtico 28 Istmo 25 Aorta descendente proximal 28 Diámetro máximo aortico 58 Aorta en el Hiato 31 El aneurisma mide 11 cm de longitud aproximadamente y es tortuoso. En la zona de origen del aneurisma se observa una angulación de 30 grados y en la zona de mayor dilatación de 60 grados con respecto a proximal. Distalmente el ángulo es de 35 grados. Válvula aórtica con gruesas calcificaciones y podría ser bicúspide Pulmones bien insuflados, sin imágenes de condensación ni nódulos. Derrame pleural bilateral asociado a atelectasia de todo el lóbulo inferior derecho, segmento lateral del LMD y segmento posterior del LII. Broncograma mucoso a derecha. No se observa linfonodos mediastínicos aumentados de tamaño. Corazón de tamaño normal. Trombosis venosa de la vena yugular derecha pericateter.
Impresión diagnóstica: Aneurisma fusiforme de la aorta descendente parcialmente trombosado con diámetro máximo de 58 mm. Valvulopatía aórtica. Derrame pleural bilateral moderado. Atelectasia-condensación en ambos lóbulos inferiores mayor a derecha Trombosis venosa yugular derecha pericateter